Descripción de hallazgos:
Árbol traqueo-bronquial principal permeable. Tubo traqueal con extremo a 52 mm de la carina. Atelectasia pasiva parcial de lóbulos inferiores. Leve engrosamiento septal liso hacia lóbulos superiores, mayor a derecha. No se observan nódulos sospechosos. Derrame pleural bilateral moderado. Corazón de tamaño normal. Leve cantidad de líquido pericárdico. Grandes vasos mediastínicos de trayecto y calibre normales. No se observan linfonodos mediastínicos aumentados de tamaño. Aumento de densidad difusa del tejido subcutáneo. Secuela de fractura del sexto arco costal anterior derecho. Esqueleto torácico sin lesiones traumáticas ni infiltrativas evidentes. Dos catéteres centrales derechos con extremo insinuado en vena cava superior. Dos sondas enterales con extremo infradiafragmático.

Impresión:
Derrame pleural moderado bilateral asociado a atelectasias pasivas bibasales.